Tomografía computada de tórax
Descripción de hallazgos: Árbol traqueo-bronquial principal permeable. Bronquiectasias cilíndricas basales derechas. Pulmones adecuadamente insuflados, sin imágenes de condensación . dos nódulos pulmonares sólidos en los segmentos anterior y lateral del lóbulo inferior derecho de hasta 4 mm, inespecíficos Superficies pleurales y pericardio sin alteraciones. Corazón de tamaño normal. Grandes vasos mediastínicos de trayecto y calibre normales. Tronco de la arteria pulmonar mide 28 mm. Ateromatosis cálcica de la aorta, troncos supraaórticos y arterias coronarias. No se observan linfonodos mediastínicos aumentados de tamaño. Esqueleto torácico sin lesiones infiltrativas. Espondilosis dorsal.
Impresión diagnóstica: Bronquiectasias cilíndricas basales derechas. Nódulos pulmonares sólidos basales derechos, inespecíficos Ateromatosis cálcica de la aorta, troncos supraaórticos y arterias coronarias.